Informe de TC de tórax
Descripción de hallazgos: Vía aérea central permeable. No se observan focos de condensación ni nódulos de carácter sospechoso. Corazón de tamaño normal. Superficies pleurales y pericardio sin alteraciones. Grandes vasos mediastínicos de trayecto y calibre normales. No se observan linfonodos mediastínicos aumentados de tamaño. Esqueleto torácico sin lesiones destructivas evidentes. Pequeña lesión nodular sólida de 7 mm, redondeada y bien definida, que se localiza superficial al músculo infraespinoso, en el espesor del tejido celular subcutáneo de la pared torácica posterolateral derecha (imagen 93). Masa de la cola pancreática con gruesa calcificación central, ya conocida.
Impresión diagnóstica: Examen sin evidencias de diseminación intratorácica de primario conocido. Nódulo subcutáneo en la pared posterolateral derecha, no caracterizable por este método. De estimarse necesario puede ser evaluado con ecografía.